Tomografía computada de tórax

Hallazgos:
Adecuada opacificación de la arteria pulmonar y sus ramas primarias. El tronco de la arteria pulmonar mide 2,5 cm. Se observa un defecto de llene, compatible con trombo que ocluye parcialmente la arteria para el bronquio interlobar e inferior derecho. Corazón aumentado de tamaño en forma difusa con relación VD/VI menor a uno. Aorta de calibre normal con placas calcificadas en su pared. Árbol traqueobronquial principal permeable, con finas calcificaciones en su pared. Pulmones moderadamente insuflados, con imágenes de condensación atelectasica en ambas bases Moderado derrame pleural bilateral. Formacion hipodensa, de 30 UH, redondeada que impresiona depender del lobulo tiroideo izquierdo, que desplaza la traquea hacia contralateral, que mide 40 x 40 x 60 mm aproximadamente en sus ejes anteroposterior, transversal y longitudinal respectivamente.

Impresión:
Tromboembolismo pulmonar de arteria lobar inferior derecha e interlobar, sin signos de sobrecarga ventricular derecha. Moderado derrame pleural bilateral. Cardiomegalia. Lesión quistica tiroidea izquierda que se sugiere estudiar en forma dirigida.